Hallazgos:
Tráquea y bronquios principales permeables. Parénquima pulmonar no observo focos de condensación ni signos de compromiso intersticial. Hay varias opacidades lineales en ambas bases pulmonares, que pueden corresponder a cicatrices o atelectasias subsegmentarias. En el segmento lateral del lóbulo medio se observa un nódulo no calcificado de 2 mm. No observo derrame pleural. La aorta y la arteria pulmonar mantienen calibre normal. Corazón de tamaño normal, no hay alteraciones en el pericardio. No observo adenopatías mediastínicas.

Impresión diagnóstica:
Pequeño nódulo pulmonar, de naturaleza más probablemente benigna.